Hallazgos:
Árbol tráqueo-bronquial principal permeable. Alteración difusa de la arquitectura pulmonar caracterizado por opacidad reticular subpleural distribuido difusamente en lóbulos superiores e inferiores, tanto periférico como peribroncovascular, asociado a bronquiectasias por tracción, sin panalización. En fase espirativa no se observan áreas de atrapamiento aéreo. Nódulo en lóbulo inferior derecho, de 6,6 mm (imagen 29) . Nódulo de 5 mm, cisural derecho (imagen 61). Nódulo en lóbulo inferior izquierdo, de 6 mm (imagen 81). Nódulo en lóbulo medio, clínico, de 5 mm (imagen 78). Grandes vasos tortuosos, permeables. Dilatación de arterias bronquiales hasta 3,7 mm. Tronco de la arteria pulmonar mide 32 mms. Calcificaciones aórticas parietales. Cardiomegalia global. No se observa adenopatías mediastínicas. Gran hernia hiatal con ascenso de fondo y cuerpo del estómago, sin vólvulos. En estructura ósea se ve aplastamientos vertebrales e hiperlordosis cervical, acuñamiento de T11 y D2, L3, L4 y L5.

Impresión:
Múltiples nódulos pulmonares de aspecto indeterminado. Enfermedad intersticial difusa, con elementos de fibrosis, patrón de posible UIP. Cardiomegalia global asociado a dilatación del tronco de la arteria pulmonar. Dilatación de arterias bronquiales. Derrame pleural bilateral. Gran hernia hiatal, no complicada. Ateromatosis aórtica. Acuñamientos vertebrales dorsal y lumbares.